INFORME DE TC DE TÓRAX
HALLAZGOS: Tráquea y bronquios principales permeables. Tubo de traqueostomía bien situado, con secciones por sobre el balón. En pulmón izquierdo han aparecido algunos focos de relleno alveolar y múltiples nódulos pulmonares centrolobulillares, algunos de distribución tipo árbol en brote y que comprometen predominantemente los lóbulos superior e inferior izquierdos, siendo algo menores en la língula. El foco de condensación cavitado del segmento anterior del lóbulo superior derecho y los restantes focos bilaterales ya conocidos no muestran cambios significativos. Persiste el engrosamiento septal liso pulmonar bilateral de aspecto congestivo. Derrame pleural bilateral leve, mayor izquierda. Ya no se observa el lóculo de la cavidad pleural izquierda. Persiste la imagen de atelectasia del segmento basal posterior del lóbulo inferior izquierdo. Aumento del diámetro del tronco pulmonar, mide 38 mm. Adenopatía retrotraqueal de 11 mm. Vía venosa yugular izquierda con extremo distal del catéter en innominada. Resto del examen sin cambios que consignar.
IMPRESIÓN: Se han agregado múltiples opacidades nodulares centrolobulillares en pulmón izquierdo, de aspecto infeccioso inflamatorio (bronquiolitis infecciosa). Los focos de condensación ya conocidos permanecen sin cambios. Persisten los signos de congestión pulmonar. Leve derrame pleural bilateral.